Informe de TC de tórax
Descripción de hallazgos: Adecuado contraste de arteria pulmonar y ramas principales. No se observa defecto de llene sugerente de trombos. El tronco de la arteria pulmonar es de calibre normal, mide aproximadamente 21 mm. Leve aumento de tamaño de las cavidades cardiacas derechas. Aorta torácica permeable y de calibre conservado. Linfonodos mediastínicos de hasta 10 mm. Vía aérea principal permeable. Persiste opacidad nodular en la periferia de la língula sin variaciones significativas de tamaño respecto a tomografía del 23 septiembre de 2013, aunque de significativa menor densidad. Atelectasias subsegmentarias en el lóbulo inferior izquierdo. Leve derrame pleural izquierdo, de leve mayor cuantía que en examen previo, asociado a discreto engrosamiento de la pleura adyacente. No se observa neumotórax.
Impresión: Examen sin evidencias de tromboembolismo pulmonar. Opacidad focal lingular, de menor densidad que en examen previo, posiblemente de naturaleza inflamatoria. Leve derrame pleural izquierdo de mayor cuantía que en examen previo y discreto engrosamiento pleural.